HALLAZGOS: Adecuado contraste de la arteria pulmonar y sus ramas principales. No se observa defectos de llene en sugerentes de trombos. Tronco de la arteria pulmonar de calibre normal, mide 28 mm. Leve aumento relativo de tamaño del VD, con relación VD/ VI mayor de 1. Calcificaciones coronarias. No se observa derrame pericárdico. Aorta torácica de calibre normal, con calcificaciones parietales. No se observa adenopatías mediastínicas. Derrame pleural laminar bilateral. Vía aérea principal permeable. No se observa focos de condensación. Atelectasia bibasales. No se observa nódulos pulmonares sospechosos. Osteopenia difusa. Fracturas costales bilaterales con signos de consolidación. Acuñamiento de T8.
IMPRESIÓN DIAGNÓSTICA: Sin evidencias de tromboembolismo pulmonar. Cardiomegalia leve. Ateromatosis aortocoronaria. Derrame pleural laminar bilateral. Acuñamiento vertebral dorsal.